Tomografía computada de tórax

Hallazgos:
Árbol traqueo-bronquial principal permeable. Focos de condensación y atelectasia de los segmentos superiores y basales de ambos lóbulos inferiores. Pequeño nódulo calcificado de aspecto benigno en el segmento apical del LSD. No se observa derrame pleural ni neumotórax. Corazón aumentado de tamaño. No se observa derrame pericárdico. Dilatación del tronco de la arteria pulmonar y de sus ramas derecha e izquierda, mide hasta 32mm de diámetro. Resto de los grandes vasos mediastínicos de trayecto y calibre normales. No se observan linfonodos mediastínicos aumentados de tamaño. Sonda enteral con extremo en estómago. Tubo endotraqueal a 36mm de la carina.

Impresión diagnóstica:
Focos de condensación y atelectasia de los segmentos superiores y basales de ambos lóbulos inferiores. En este contexto clínico considerar neumonía por aspiración. Dilatación del tronco de la arteria pulmonar y de sus ramas derecha e izquierda. Cardiomegalia.